Hallazgos: Adecuado contraste de arteria pulmonar y ramas principales. No se observa defectos de llene sugerentes de trombos. Tronco de la arteria pulmonar aumentada de calibre hasta 49 mm. Aorta torácica de calibre normal. Corazón aumentado de tamaño, a expensas de cavidades derechas, las que presentan engrosamiento de sus paredes. Leve cantidad de líquido pericárdico y en mediastino anterior con algunas burbujas de gas, que impresionan en contexto post quirúrgico. Linfonodos mediastínicos de tamaño normal. Vía aérea principal permeable. Focos de condensación que comprometen el lóbulo superior derecho, segmento ápico-posterior de lóbulo superior izquierdo, parte del lóbulo medio, língula y lóbulos inferiores. Densidades nodulares en vidrio esmerilado centro-lobulillares pulmonares bilaterales, que pueden estar en el contexto de hipertensión pulmonar. Leve derrame pleural izquierdo y laminar a derecha. Alambres de cerclaje esternales continuos.
Impresión: Examen sin evidencias de tromboembolia pulmonar. Signos de hipertensión pulmonar y sobrecarga derecha. Cambios de aspecto post quirúrgicos en mediastino anterior. Leve derrame pericárdico. Focos de condensación pulmonar bilateral, que podrían ser de etiología infecciosa. Derrame pleural leve a izquierda y laminar a derecha.